TC de tórax

Hallazgos:
Aorta y arteria pulmonar de calibre normales. Extensa calcificación del arco aórtico, segmento ascendente y arterias coronarias. Corazón de tamaño normal, calcificación del anillo de la mitral. No hay derrame pleural ni pericárdico. En el mediastino no se observa adenopatías, Dilatación difusa del esófago, asociado a una hernia hiatal por deslizamiento. Tráquea y bronquios principales permeables. Pulmones insuflados, con mínimo enfisema, algunos lóbulos hiperlúcidos y bronquiectasias cilíndricas en los lóbulos inferiores, se asocia a discreto patron reticular periferico bibasal. Nódulo calcificado en la base pulmonar derecha. No observo nódulos pulmonares sospechosos. Fracturas costales izquierdas de aspecto antiguo. Extensos cambios degenerativos humerales derechos, de columna dorsal y aplastamiento de cuerpos vertebrales dorsales inferiores.

Impresión:
Sin evidencias de diseminación torácica. Hernia hiatal por deslizamiento, asociada a signos de un trastorno motor esofágico. Nódulos calcificados pulmonares. Elementos de alteracion pulmonar intersticial, de patron no consistente con UIP. Extenso ateroma de la aorta torácica.